Descripción de hallazgos: Examen técnicamente adecuado, con buena opacificación de la arteria pulmonar y sus ramas. No se observan defectos de llene en el árbol arterial pulmonar compatibles con trombos. Tronco de la arteria pulmonar de 26 mm de diámetro. Cámaras cardiacas de tamaño conservado, con relación VD/VI < 1. Calcificaciones parietales coronarias y del plano valvular aórtico. Grandes vasos mediastínicos de trayecto y calibre normales. Ateromatosis aórtica y de vasos supraaórticos. No se observan linfonodos mediastínicos aumentados de tamaño. No se identifica derrame pleural ni pericárdico. Árbol traqueo-bronquial principal permeable. Pulmones adecuadamente insuflados, sin imágenes de condensación ni nódulos sospechosos. Bandas atelectásicas subsegmentarias bibasales. Fractura vertebral por compresión del cuerpo de L1. Imagen hiperdensa heterogénea redondeada de 12 mm, anterior al cartílago cricoides y medial al músculo esternohioideo derecho, cefálico a la tiroides y de similar densidad con el medio de contraste a esta.
Impresión: Examen sin evidencias de tromboembolismo pulmonar. Nódulo hiperdenso cervical anterior, que pudiese tener un origen tiroideo. Ateromatosis aórtica, supraaórtica y de coronarias.